Informe de TC de tórax
Descripción de hallazgos: Tráquea y bronquios principales permeables, de calibre conservado. Enfisema centrilobulillar y paraseptal bilateral, con bulas en lóbulos inferiores y lóbulo medio, de similar distribución. Nódulo de 7 mm en el lóbulo superior derecho, sin cambios respecto a estudios previos. Hay una imagen nodular alargada también en el lóbulo medio, sin cambios al comparar con previos. No se observan focos de condensación. Superficies pleurales y pericardio sin alteraciones. Orígen bovino de la arteria carótida común izquierda, como variante anatómica. El resto de los grandes vasos mediastínicos, son de trayecto y calibre conservado. Placas de ateroma calcificadas parietales aórticas. Corazón de tamaño normal. Linfonodos hiliares y mediastínicos menores a 10 mm de diámetro menor. Cambios degenerativos de la columna dorsal.
Impresión: Nódulo pulmonar en el lóbulo superior derecho y opacidad nodular en el lóbulo medio, estables desde Mayo del 2012. Enfisema pulmonar. Ateromatosis cálcica de la aorta.